TC de tórax
Hallazgos: Trombosis vena cava, Obs cáncer vesicular. Hallazgos. Adecuado contraste de la arteria pulmonar y sus ramas principales. No se observa defectos de llene compatibles con trombos. Tronco arterial pulmonar de calibre normal. Corazón de tamaño normal, con relación VD VI menor de 1. Calcificaciones coronarias y signos de cirugía de revascularización miocárdica. Aorta de calibre normal, con placas de ateroma parcialmente calcificadas. Linfonodos mediastínicos subcarinal, paracardíacos derechos e hiliares bilaterales de hasta 22 mm en el eje menor. Leve derrame pleural derecho. Vía aérea principal permeable, de paredes engrosadas. No se observa focos de condensación. Leve enfisema centrolobulillar. Nódulos pulmonares bilaterales sólidos de distribución al azar, de distintos tamaños, el mayor de 23 mm en la língula. Esqueleto torácico sin lesiones infiltrativas. Alambres de esternotomía continuos. Hígado aumentado de tamaño, con múltiples lesiones hipodensas de aspecto neoplásico. Adenopatías retroperitoneales, leve a moderada ascitis y nódulos omentales y peritoneales, compatibles con carcinomatosis peritoneal.
Impresión: Sin evidencias de tromboembolismo pulmonar. Nódulos pulmonares bilaterales compatibles con implantes secundarios. Adenopatías mediastínicas e hiliares bilaterales. Leve enfisema pulmonar. Leve derrame pleural derecho. Ateromatosis aortocoronaria.